HALLAZGOS:
Examen con artefactos de movimiento, lo que impide la correcta evaluación de ambas bases pulmonares. Árbol traqueo-bronquial principal permeable. Algunas opacidades mal definidas, con áreas de atenuación en vidrio esmerilado adyacentes, en el segmento posterior del lóbulo superior derecho. Imágenes de árbol en brote en el lóbulo superior izquierdo. Atelectasias pasivas en los segmentos posteriores del pulmón derecho. Bandas atelectásicas en el lóbulo medio y segmento lingulares. Aparente enfisema paraseptal en los lóbulos inferior derecho y medio. Nódulo sólido de 20 mm en segmento lingular inferior. Leve a moderado derrame pleural derecho y leve a izquierda. No se observa neumotórax. Pericardio sin alteraciones. Corazón de tamaño normal. Grandes vasos mediastínicos de trayecto y calibre normales. Extensa ateromatosis calcificada aórtica y de vasos supraaórticos. Calcificaciones en válvula aórtica y arterias coronarias. Adenopatía subcarinal de 13 mm. Esqueleto torácico sin lesiones traumáticas ni infiltrativas evidentes. Incidentalmente se identifica hidroureteronefrosis severa izquierda, sin cambios significativos con respecto estudio previo. Lesiones aspecto osteolítico en los cuerpos vertebrales T3 y T4.

IMPRESIÓN:
Los hallazgos descritos ambos lóbulos superiores pueden estar un contexto inflamatorio - Infeccioso. Nódulo sólido en el segmento lingular inferior, de etiología indeterminada. Se sugiere controlar con nuevo TC de tórax cuando ceda el cuadro agudo actual. Aparente enfisema pulmonar. Derrame pleural bilateral, mayor a derecha, asociado a atelectasias pasivas de los segmentos posteriores del pulmón derecho. Ateromatosis calcificada aórtica, vasos supraaórticos, arterias coronarias. Calcificaciones en válvula aórtica. Persiste la hidroureteronefrosis severa izquierda, sin cambios significativos. Lesiones de aspecto osteolítico en los cuerpos vertebrales T3 y T4.